INFORME DE TC DE TÓRAX
HALLAZGOS: Tubo endotraqueal con su extremo distal a 35 mm de la carina. Se obtiene adecuado contraste a nivel del tronco y las ramas segmentarias de la arteria pulmonar. No se observan defectos de llenado sugerentes de trombos. Calibre del tronco de la arteria pulmonar alcanza 27 mm, sin embargo existe dilatación de sus ramas principales derecha e izquierda. La relación entre el diámetro del ventrículo derecho y el ventrículo izquierdo es menor a 1. pero existe cardiomegalia e importante crecimiento auricular derecho. No se observa derrame pericárdico. Derramen pleural laminar bilateral. El calibre de las arterias bronquiales se encuentra dentro de lo normal. El diámetro de las arterias segmentarias es mayor que el de los bronquios segmentarios. A nivel del parénquima pulmonar se observa marcado panal de abeja difuso más de predominio periférico y basal, asociado a atenuación en vidrio esmerilado difusa. No se observan focos de condensación. Múltiples adenopatias mediastínicas en ventana aorto-pulmonar, pretraqueales, paratraqueales derechas, y subcarinales.
IMPRESIÓN DIAGNÓSTICA: Examen negativo para TEP. Hallazgos compatibles con patrón de fibrosis pulmonar UIP, asociado a signos de hipertensión pulmonar. Y probable cuadro infeccioso sobreagregado. Que puede tener componente de distress respiratorio. Multiples adenopatias mediastínicas. Derrame pleural laminar bilateral.